TOMOGRAFÍA COMPUTADA DE TÓRAX
DESCRIPCIÓN DE HALLAZGOS: Árbol traqueo bronquial principal permeable. No se observan imágenes de condensación. Pequeño nódulo sólido de 5 mm a nivel del lóbulo inferior derecho, sin cambios respecto a examen previo. Pequeño nódulo calcificado de 3 mm a nivel del lóbulo medio derecho, sin cambios respecto a examen previo. Áreas de enfisema de predominio paraseptal bilateral. Grandes vasos mediastínicos de trayecto y calibre normales. Aorta con calcificaciones parietales. Suturas de esófago-entero anastomosis. No se observan linfonodos aumentados de tamaño. Corazón de tamaño normal. Placas pleurales bilaterales, sin cambios respecto a exámenes previos No se observa derrame pleural. Esqueleto torácico sin lesiones.
IMPRESIÓN: Nódulo sólido de 5 mm a nivel del lóbulo inferior derecho de naturaleza indeterminada, sin cambios respecto a examen anterior. Enfisema pulmonar. Placas pleurales sin cambios respecto a exámenes previos.